Descripción de hallazgos:
Vía aérea principal permeable. Nódulos pulmonares bilaterales sin cambios, algunos de ellos calcificados. No han aparecido nuevos nódulos. No se observan focos de condensación. Tenue engrosamiento reticular periférico sin cambios. Superficies pleurales y pericardio sin alteraciones. Grandes vasos mediastínicos de calibre conservado. Leve dilatación de arterias bronquiales. Vía venosa con extremo distal en vena cava superior. Ateromatosis aórtica. Corazón de tamaño normal. No se observan linfonodos mediastínicos aumentadas de tamaño. Nódulos tiroideos bilaterales. No se observan lesiones óseas destructivas en el esqueleto torácico. Lesión lipomatosa intramuscular en pared costal derecha, sin cambios.

Impresión:
Control de cáncer de colon sin evidencia de compromiso secundario en el tórax. Engrosamiento reticular periférico sin cambios. Ateromatosis aórtica. Nódulos tiroideos.